Informe de TC de tórax

Hallazgos:
Árbol traqueobronquial principal permeable. Bronquiectasias por tracción en lóbulo inferior derecho. Banda pleuroparenquimatosas retráctil apical derecha con algunas calcificaciones en su espesor, de aspecto cicatricial. Nódulos calcificados benignos en ambos lóbulos superiores y en lóbulo inferior derecho, con uno de mayor tamaño de 16 mm en el lóbulo superior izquierdo (Imagen 115). Los restantes nódulos son menores de 4 mm. No se observan nódulos sospechosos. No se aprecia derrame pleural. Pericardio sin alteraciones. Corazón de tamaño normal. Calcificaciones en arterias coronarias. Gruesa calcificación en el plano de valvular mitral. Grandes vasos mediastínicos de trayecto y calibre normales. Calcificaciones parietales de la aorta y del origen de la subclavia izquierda. Como variante anatómica existe origen común del tronco braquiocefálico y de la arteria carótida izquierda. Adenopatía hiliar derecha de 13mm. No se observan otros linfonodos mediastínicos mayores de 10 mm. Calcificaciones en linfonodos subcarinal e hiliar derecho. No se aprecia lesiones óseas traumáticas ni destructivas evidentes en el esqueleto torácico. Marcado aumento del tamaño de la glándula tiroides, no identificando lesiones nodulares evidentes por este método estudio

Impresión:
Nódulos pulmonares y linfonodos calcificados, así como bandas pleuroparenquimatosas de aspecto cicatricial, hallazgos que pueden estar en el contexto de secuelas de TBC. Adenopatía hiliar derecha, inespecífica Ateromatosis aortocoronaria y de vasos supraaórticos. Calcificación valvular mitral. Bocio. Considerar estudio dirigido ecográfico en caso de estimarse clínicamente necesario.